Hallazgos:
Árbol traqueo bronquial principal permeable. Engrosamiento difuso de las paredes bronquiales, de predominio en ambos bronquios fuentes. No identifico imágenes de condensación. El nódulo ubicado en el lóbulo inferior izquierdo, de 4 mm, sin cambios (imagen 193). Persisten tenues opacidades de distribución centrolobulillar en ambos lóbulos superiores, de predominio a derecha, sin cambios. No se observa derrame pleural. Corazón de tamaño normal. Pericardio sin alteraciones. Grandes vasos mediastínicos de trayecto y calibre conservado. Como variante anatómica la arteria vertebral izquierda tiene su origen en el cayado aórtico. Se han hecho evidente en el presente estudio adenopatías mediastínicas, hiliar derecha de hasta 10 mm, paratraqueales superiores e inferiores a derecha, paratraqueales inferiores a izquierda y subcarinales, esta última de hasta 19 x 25 mm, no presentes en estudio previo. También se observan linfonodos cervicales inferiores aumentados de tamaño de hasta 10 mm. Esqueleto óseo torácico sin evidencias de lesiones óseas traumáticas ni destructivas.

Impresión:
Adenopatías mediastínicas, no presentes en estudio previo. Pequeño nódulo pulmonar izquierdo estable.